Descripción de hallazgos: Árbol tráqueo-bronquial principal permeable. Grandes vasos mediastínicos de trayecto y calibre normal. Pulmones bien insuflados, sin sombras de condensación ni nódulos. No se observa derrame pleural. No se observa linfonodos mediastínicos aumentados de tamaño. Cámaras cardíacas de tamaño normal.
Impresión: Examen sin signos de diseminación intratorácica de su enfermedad de base.